Tomografía computada de tórax

Hallazgos:
Árbol traqueo-bronquial principal permeable. No se observa foco de condensación ni nódulos sospechosos. Escasas imagenes reticulares inespecificas subpleurales en el LID. No se observa derrame pleural ni pericárdico. Corazón de tamaño normal. Ateromatosis coronaria. Grandes vasos mediastínicos de calibre conservado. Esqueleto torácico sin lesiones destructivas. Cambio degenerativos dorsales. Glándula tiroides levemente aumentada tamaño.

Impresión:
Ateromatosis coronaria. Bocio tiroideo.